HALLAZGOS: Árbol traqueo bronquial principal permeable. Tubo traqueal a 49 mm de la carina. Derrame pleural bilateral leve mayor a derecha, con atelectasia pasiva de segmentos posteriores de los lóbulos inferiores. No se observa imágenes de condensación. No se observa nódulos sospechosos. Enfisema paraseptal y centrolobulillar leve asociado a algunas bulas aisladas de hasta 15 mm. Superficie pericárdica sin alteraciones. Corazón de tamaño normal. Tronco de la arteria pulmonar y aorta de trayecto y calibre normales. Placas de ateroma calcificadas aórticas, vasos supraaórticos y arterias coronarias. Linfonodos mediastínicos hasta 10 mm. Esqueleto torácico sin lesiones traumáticas ni infiltrativas evidentes. Catéter yugular derecho con extremo distal en aurícula derecha y catéter yugular izquierdo con extremo distal en vena subclavia izquierda. Sonda enteral enhebrando esófago con extremo distal intragástrico. Nódulos tiroideos bilaterales hipodensos. Leve ascitis.
IMPRESIÓN: Leve derrame pleural bilateral mayor a derecha. Enfisema pulmonar. Ateromatosis aórtica, coronaria y de troncos supraaórticos. Nódulos tiroideos. Ascitis.